Informe de TC de tórax

Hallazgos:
Adecuada opacificación de la arteria pulmonar y sus ramas. En las ramas arteriales para el segmento lingular y para el lóbulo inferior izquierdo, se identifica un defecto de llene central, compatible con un trombo. Tronco de la arteria pulmonar de 22 mm de diámetro. Cámaras cardiacas de tamaño conservado, con relación VD/VI < 1. Grandes vasos mediastínicos sin alteraciones. Arterias bronquiales de calibre normal. No se observan linfonodos mediastínicos aumentados de tamaño. Superficies pleurales y pericardio sin alteraciones. Árbol traqueo-bronquial principal permeable. Bronquiectasia aislada en el segmento anterior de lóbulo superior derecho. No se observa imágenes de condensación ni nódulos sospechosos. Esqueleto torácico sin lesiones traumáticas ni infiltrativas evidentes.

Impresión diagnóstica:
Tromboembolismo pulmonar izquierdo de aspecto reciente, sin signos de sobrecarga ventricular.